Informe de TC de tórax

Hallazgos:
Examen con artefactos de movimiento, en estas condiciones se observa: Árbol traqueo-bronquial principal permeable. Engrosamiento septal bilateral, asociado a opacidades en vidrio esmerilado peribroncovasculares, parcheadas y confluentes, en situación declive, de predominio ambos lóbulos inferiores. Atelectasias subsegmentarias basales posteriores bilaterales. No se identifica imágenes de condensación ni nódulos. Leve derrame pleural bilateral. Pericardio sin alteraciones. Corazón aumentado de tamaño. Calcificaciones en arterias coronarias y válvula aortica. Grandes vasos mediastínicos de trayecto y calibre normales. Ateromatosis cálcica del cayado y aorta descendente. No se observa linfonodos mediastínicos aumentados de tamaño. Esqueleto torácico sin lesiones. Espondilosis dorsal multisegmentaria.

Impresión:
Signos de edema pulmonar bilateral. Leve derrame pleural bilateral, asociado a atelectasias pasivas posteriores bibasales. Cardiomegalia. Ateromatosis cálcica aortica y de arterias coronarias. Espondilosis dorsal multisegmentaria.